TC de tórax
Hallazgos: Arbol traqueobronquial principal permeable. Pequeño hidroneumotórax residual basal anterior derecho. Pequeño foco de condensación periferico en el lóbulo medio y en el segmento basal lateral del lóbulo inferior derecho, este ultimo con una imagen hipodensa central que impresiona corresponder a pequeño derrame subpulmonar encapsulado. Finas bandas atelectásicas adyacentes. Grandes vasos mediastínicos de calibre y trayecto normal. Corazón de tamaño normal. Linfonodos de mediastino, de tamaño dentro de rangos normales.
Impresión: Pequeño loculo de hidroneumotórax residual basal anterior, de menor cuantía que en examen previo. Focos de condensación posiblemente atelectásicos en lóbulo medio y basal derecho.